TC DE TÓRAX

DESCRIPCIÓN DE HALLAZGOS:
Estudio de importante artefacto de movimiento, en estas condiciones: Árbol traqueo-bronquial principal permeable. Pulmones adecuadamente insuflados. Opacidades en vidrio esmerilado difusas bilaterales, de predominio en áreas dependientes y en todos los lóbulos pulmonares, asociadas a pequeños focos de condensación bibasales con algunos signos de organización. No se observan nódulos sospechosos. Superficies pleurales y pericardio sin alteraciones. Corazón de tamaño normal. Grandes vasos mediastínicos de trayecto y calibre normales. Leve ateromatosis cálcica del arco aórtico y aorta descendente. Adenopatías paratraqueales derechas, subcarinales, hiliares bilaterales y paraesofágicas de hasta 17 mm. Espondilosis dorsolumbar multisegmentaria. No se observan lesiones óseas de pared fina. Leve dilatación y engrosamiento parietal concéntrico del esófago torácico. Pequeña hernia hiatal.

IMPRESIÓN DIAGNÓSTICA:
Presencia de áreas en vidrio esmerilado difusas bilaterales, con pequeñas focos de condensación con signos de organización. Hallazgos imagenológicos sugerentes de neumonía COVID 19. Engrosamiento concéntrico parietal del esófago torácico, inespecífico. Adenopatías mediastínicas e hiliares.